Hallazgos:
Árbol traqueobronquial principal permeable. Persisten lesiones cavitadas con contenido de partes blandas en el ápice pulmonar derecho, las mejor delimitadas (imágenes 52,62 y 63), miden 30, 29 y 13 mm respectivamente. Las de mayor tamaño no presentan variación significativa respecto estudio previo, la de menor tamaño se delimita mejor en este estudio. Alteración de la arquitectura del segmento apical y posterior del LSD caracterizado por atelectasia cicatricial y reemplazo del parénquima pulmonar por bronquiectasias cilíndricas y saculares. Bronquiectasias y opacidades irregulares, algunas de ellas nodulares en el segmento superior del LID y en el LSI, sin mayores cambios. No se observan nuevas opacidades pulmonares. No se identifican focos de condensación ni nódulo pulmonar de aspecto sospechoso. Sin derrame pleural. Leve engrosamiento de la pleura torácica en relación al aspecto posterior del LSD. Grandes vasos mediastínicos de trayecto y calibre habituales. Corazón de tamaño normal, sin derrame pericárdico. No se observan linfonodos mediastínicos aumentado de tamaño. Nódulo tiroideo izquierdo de 13 mm. Esqueleto óseo torácico sin lesiones de aspecto agresivo.

Impresión diagnóstica:
Persisten lesiones cavitadas en el ápice pulmonar derecho, con contenido de aspergilomas, de similar tamaño y una presenta mejor definición. Bronquiectasias y atelectasia cicatricial en el lóbulo superior derecho y segmento superior del LID y de menor severidad en el lóbulo superior izquierdo, sin mayor variación respecto al estudio previo. Nódulo tiroideo izquierdo.